Tomografía computada de tórax
Antecedentes clínicos: Mesotelioma peritoneal operado. Se compara con examen de junio de 2017. Hallazgos Árbol traqueo bronquial principal permeable. No se observa imágenes de condensación. Persiste sin cambios la opacidad nodular de 4 mm del segmento anterior del lóbulo superior izquierdo (imagen 91). No han aparecido nuevos nódulos. Algunas atelectasias subsegmentarias bibasales. Superficies pleurales y pericardio sin alteraciones. Corazón de tamaño normal. Grandes vasos mediastínicos de calibre y trayecto normales. No se observa linfonodos mediastínicos aumentados de tamaño. Esqueleto torácico sin lesiones traumáticas ni infiltrativas evidentes.
Impresión: Pequeña opacidad nodular en el lóbulo superior izquierdo, sin cambios.